Informe de TC de tórax
Hallazgos: Examen técnicamente adecuado, con buena opacificación de la arteria pulmonar y sus ramas principales y segmentarias. No se observan defectos de llene en el árbol arterial pulmonar compatibles con trombos. Tronco de la arteria pulmonar de 25 mm de diámetro. Cámaras cardiacas de tamaño conservado, con relación VD/VI < 1. Grandes vasos mediastínicos sin alteraciones. Linfonodos mediastínicos prominentes, de tamaño normal. No se identifica derrame pleural. Pericardio sin alteraciones. Árbol traqueo-bronquial principal permeable. En espiración. Pulmones hipoinsuflados. Vidrio esmerilado difuso y parcheado bilateral que compromete todo los lóbulos pulmonares, probablemente secundario a hipoinsuflación. No se identifican imágenes de condensación ni nódulos pulmonares mayores 5 mm de diámetro. Leve retículo subpleural basal bilateral asociado a bronquiectasias y bronquiolectasias por tracción, presentes en estudio previo. Acuñamiento cuerpo vertebral de T8, de similar magnitud en estudio previos
Impresión diagnóstica: Examen sin evidencias de tromboembolismo pulmonar agudo. Vidrio esmerilado difuso bilateral que compromete todo los lobulos pulmonares probablemente secundario a hipoinsuflación. Considerar compromiso inflamatorio - infecciosos en el diagnóstico diferencial, controlar. Retículo subpleural basal y bronquiectasias bibasales, similares a estudio previo. Acuñamiento del cuerpo vertebral de T8.